TC de tórax
Descripción de hallazgos: Árbol traqueo bronquial principal permeable. No se observan focos de condensación. Tres nódulos pulmonares sólidos de 5 mm en los segmentos basal posterior y basal lateral del lóbulo inferior derecho (imágenes 91, 116 y 120) . Patrón reticular pulmonar bilateral de predominio basal y periférico, con algunas bronquiolectasias por tracción, especialmente en la base izquierda y leve vidrio esmerilado. No se observa panal. Cámaras cardíacas de tamaño conservado. Calcificaciones coronarias. Grandes vasos mediastínicos de calibre normal. Placas ateromatosas cálcicas aórticas y en troncos supraaórticos. No se observan linfonodos mediastínicos aumentados de tamaño. Pequeña adenopatía hiliar derecha de 7 mm. Linfonodos axilares levemente aumentados de tamaño. No se observa derrame pleural ni pericárdico. Esqueleto torácico sin lesiones destructivas.
Impresión diagnóstica: Nódulos pulmonares en el lóbulo inferior derecho, de aspecto indeterminado. Signos de fibrosis pulmonar, con patrón de posible UIP. Ateromatosis cálcica aórtica, coronaria y de troncos supraaórticos. Adenopatía hiliar derecha y linfonodos axilares levemente aumentados de tamaño.